TOMOGRAFÍA COMPUTADA DE TÓRAX

HALLAZGOS:
Adecuado contraste de arteria pulmonar y ramas principales. No se observan defectos de llene en el árbol arterial pulmonar compatibles con trombos. Tronco de la arteria pulmonar de calibre normal. Corazón de tamaño conservado, con una relación VD/VI menor a 1. Aorta torácica de calibre normal, con placas ateromatosas calcificadas. Tráquea y bronquios principales permeables. Engrosamiento nodular y calcificaciones de la pared anterior y lateral de la tráquea. Atelectasia del lóbulo medio. En el lóbulo inferior derecho hay una banda atelectásica y engrosamiento difuso de paredes bronquiales. En el segmento posterior y lateral hay pequeñas áreas de compromiso del espacio aéreo y opacidades nodulares centrolobulillares. El lóbulo inferior izquierdo está disminuido de volumen y en el segmento basal posterior y basal lateral se identifican focos de relleno alveolar de distribución peribronquial, con densidad de tejido adiposo, otro foco nodular hipodenso en segmento medial del LM. En el lòbulo inferior derecho se observa una atelectasia lineal. No se observa derrame pleural. En el mediastino no hay linfonodos aumentados de tamaño. Ateromatosis aórtica. Corazón de tamaño normal. Ascenso diafragmático derecho, posiblemente una eventración.

IMPRESIÓN:
Examen negativo para tromboembolismo pulmonar. Las áreas de relleno alveolar de densidad grasa descritas en LII y LM sugieren neumonía lipoidea. Atelectasia del lóbulo medio. Bandas atelectásicas basales bilaterales. Traqueobroncopatía osteocondroplástica.